Informe de TC de tórax
Hallazgos: Arteria pulmonar a nivel de la bifurcación de calibre normal. Árbol tráqueo-bronquial principal permeable. engrosamiento de paredes bronquiales. Grandes vasos mediastínicos de trayecto y calibre normal. Pulmones bien insuflados, sin imágenes de condensación ni nódulos. No se observa derrame pleural. No se observa linfonodos mediastínicos aumentados de tamaño.
Impresión diagnóstica: Algunos signos de bronquitis cronica.